TOMOGRAFÍA COMPUTADA DE TÓRAX
DESCRIPCIÓN DE HALLAZGOS: La masa pulmonar del lóbulo inferior izquierdo ha aumentado de tamaño, actualmente mide 9.4 x 7.5 cm. en sus ejes mayores. Contacta ampliamente con la superficie pleural. El en parénquima pulmonar adyacente se observa septos engrosados que sugieren compromiso del conectivo linfático. Aumento de tamaño significativo de las adenopatías mediastínicas subcarinales , aorto pulmonares y para aórticas. Han aumentado de tamaño además algunos linfonodos paratraqueales derechos alcanzando hasta 2.4 y 2 cm. de diámetro y algunos linfonodos mediastínicos superiores, alcanzando hasta 16 mm. de diámetro. Las estructuras vasculares mediastínicas no presentan alteraciones salvo una discreta compresión de la rama izquierda de la arteria pulmonar por las adenopatías aorto-pulmonares. Cámaras cardíacas de tamaño normal. No se observa derrame pericárdico. No se observa derrame pleural.
IMPRESIÓN: Aumento de tamaño de la masa pulmonar del lóbulo inferior izquierdo y de las adenopatías mediastínicas